HALLAZGOS: Aorta torácica de calibre y trayecto conservados en todos sus segmentos, sin imágenes parietales hiperdensas ni flap de disección. Orígenes de los troncos supraaórticos permeables y de calibre normal. Ateromatosis aórtica y de los troncos supraaorticos. Tronco de la arteria pulmonar de 26 mm de diámetro. Corazón de tamaño normal. No se observa derrame pericárdico. Calcificaciones coronarias. No se observa linfonodos mediastínicos aumentados de tamaño. Árbol traqueo-bronquial principal permeable, con algunas secreciones endoluminales. Parénquima pulmonar sin imágenes de condensación ni nódulos de aspecto sospechoso. Opacidades en banda de aspecto atelectasico hacia el aspecto posterior de los LSD, LID y del LII. Tiroides heterogénea, con aumento del volumen del lóbulo derecho Esqueleto torácico sin lesiones destructivas. Nódulo de 16 mm bien delimitado con densidad de tejido adiposo en el plano muscular de la región escapular derecha, posiblemente lipoma.
IMPRESIÓN DIAGNÓSTICA: Ateromatosis aortica y coronaria. Bocio.